TC de tórax
Hallazgos: Examen técnicamente adecuado, con buena opacificación de la arteria pulmonar y sus ramas. No se observa defectos de llene el tronco de la arteria pulmonar o sus ramas principales de aspecto agudo ni crónico. Dilatación del tronco de arteria pulmonar de 35 mm, con amputación brusca de sus ramas periféricas. Dilatación de la raíz aórtica, de la aorta ascendente del arco proximal, alcanzando hasta 50 mm de diámetro en los segmentos proximales mencionados. También hay dilatación y elongación del segmento proximal de los troncos supraaórticos. Placas de ateroma parcialmente calcificadas en arco aórtico y aorta descendente, en este último segmento hipodensas de aspecto vulnerable. Crecimiento global de las cámaras cardíacas, especialmente de las aurículas. Relación VD/VI menor de 1. Calcificaciones en arterias coronarias. Pulmones hipoinsuflados, en estas condiciones no se identifican imágenes de condensación ni nódulos sospechosos. Atelectasias por decúbito. No se observa derrame pleural ni pericárdico. No se observa neumotórax. Árbol traqueo-bronquial principal permeable. No se observa linfonodos mediastínicos ni hiliares mayores de 10 mm. No se identifica lesiones óseas destructivas en el esqueleto torácico. Disminución de altura de los cuerpos vertebrales dorsales asociado a anterolistesis D5 sobre D6.
Impresión: Examen sin evidencias de tromboembolismo pulmonar. Signos de hipertensión pulmonar. Aneurisma de raíz aórtica y aorta ascendente. Ateromatosis aórtica y coronaria, con placas de aspecto vulnerable en aorta descendente.